TC DE TÓRAX

HALLAZGOS:
Árbol traqueo-bronquial principal permeable. No se observa focos de condensación. Nódulo pulmonar en el segmento basal lateral del lóbulo inferior izquierdo, de 4 mm (imagen 238), sin cambios. No han aparecido nuevos nódulos. Superficies pleurales y pericardio sin alteraciones. Grandes vasos mediastínicos son de trayecto y calibre normales. Corazón de tamaño normal. No se observa linfonodos mediastínicos aumentadas de tamaño. Esqueleto torácico sin lesiones traumáticas ni destructivas evidentes.

IMPRESIÓN DIAGNÓSTICA:
Nódulo pulmonar izquierdo de naturaleza indeterminada, sin cambios respecto a estudio previo.